Informe de TC de tórax

Hallazgos:
Tráquea y bronquios principales permeables. Estructuras vasculares mediastínicas de trayecto y calibre normal. El catéter de quimioterapia presenta su extremo distal a nivel de vena cava superior. No se observa linfonodos mediastínicos aumentados de tamaño. El nódulo de 3 mm del segmento apical del lóbulo superior derecho no presenta cambios. Corazón de tamaño normal. Pericardio fino. Fracturas costales antiguas consolidadas a izquierda.

Impresión diagnóstica:
Pequeño nódulo pulmonar con criterios de benignidad (estable en dos años de seguimiento).